TC DE TÓRAX
HALLAZGOS: Persisten numerosos nódulos de atenuación en vidrio esmerilado en el parénquima pulmonar, bilaterales, de hasta 5 mm, sin cambios significativos con respecto a estudio previo. El nódulo sólido en el segmento superior del lóbulo inferior derecho ha aumentado de tamaño, midiendo actualmente 7 mm (previamente 4 mm). Árbol tráqueo-bronquial principal permeable. Superficies pleurales sin alteraciones. Persiste leve derrame pericárdico, de discreta mayor cuantía que en examen previo. Corazón de tamaño normal. Grandes vasos mediastínicos de calibre y trayecto normales. No se observan linfonodos mediastínicos aumentados de tamaño. Esqueleto óseo sin lesiones infiltrativas evidentes. Nódulos tiroideos sin cambios. Catéter de reservorio de quimioterapia con extremo distal en tronco braquiocefálico izquierdo, sin evidencias de trombosis, sin cambios.
IMPRESIÓN: Nódulo sólido del lóbulo inferior derecho con discreto aumento de tamaño. Nódulos pulmonares bilaterales en vidrio esmerilado, sin variaciones significativas.